INFORME DE TC DE TÓRAX
HALLAZGOS: Árbol traqueo-bronquial principal permeable. Pulmones adecuadamente insuflados, sin imágenes de condensación ni nódulos. Finas atelectasias lineales en el lóbulo inferior izquierdo. Superficies pleurales y pericardio sin alteraciones. Corazón de tamaño normal. Calcificaciones coronarias y del plano valvular aórtico. Grandes vasos mediastínicos de trayecto y calibre normales. Ateromatosis del arco aórtico y aorta descendente. No se observan linfonodos mediastínicos aumentados de tamaño. Hernia hiatal con ascenso del antro y parte del cuerpo gástrico en hasta 61 mm, con rotación órgano-axial, sin signos de complicación. Colecistolitiasis. Nódulo suprarrenal izquierdo de 35 mm, indeterminado. No se observan lesiones óseas de aspecto agresivo.
IMPRESIÓN: Hernia hiatal gigante, sin signos de complicación. Ateromatosis cálcica aortocoronaria y del plano valvular aórtico. Colecistolitiasis. Nódulo suprarrenal izquierdo, indeterminado.